TC de tórax
Hallazgos: Examen limitado por artefacto de movimiento respiratorio. Arbol traqueo-bronquial permeable. Pulmones hipoinsuflados, engrosamiento septal liso de predominio basal, atelectasia pasiva bibasal. Leve enfisema pulmonar. No se observan nódulos. Corazón aumentado de tamaño en forma global, con mayor dilatación de las cavidades derechas, elemento denso de cierre CIA y en vena pulmonar superior izquierda. Dilatación del tronco de la arteria pulmonar y sus ramas. Se visualiza también moderado derrame pericárdico con realce lineal del pericardio. Vena cava superior izquierda persistente, que desemboca en seno coronario y a través de ella aurícula derecha. El resto de los grandes vasos mediastínicos se observa de trayecto y calibre normal. Moderada ateromatosis calcificada aórtica y coronaria. Múltiples linfonodos paratraqueales no confluentes que miden hasta 11 mm. Leve derrame pleural. Dilatación de la vena cava inferior con reflujo de contraste.
Impresión diagnóstica: Cardiomegalia global severa con sobrecarga de cavidades derechas y signos de reflujo tricuspideo. Derrame pericárdico moderado y signos de pericarditis. Signos de hipertensión pulmonar. Edema insterticial. Leve enfisema pulmonar. Leve derrame pleural, asociado a atelectasia bibasal.